Tomografía computada de tórax

Descripción de hallazgos:
Artefactos de movimiento que limitan parcialmente la evaluación. Tráquea y bronquios permeables. Leve engrosamiento bronquial bilateral. No se observan focos de condensación. La opacidad focal visible en el lóbulo inferior derecho estudio anterior se ha resuelto. No se observan nódulos mayores de 5 mm. Opacidades lineales basales bilaterales de aspecto residual. Pequeña banda atelectásicas anteriores bilaterales. No se observa derrame o engrosamiento pleural. Aorta torácica de trayecto y calibre conservado. Placas de ateroma en la pared aórtica. Aumento de calibre del tronco de la arteria pulmonar, mide 35 mm. Corazón aumentado de tamaño. Pericardio sin alteraciones. No se observan adenopatías hiliares o mediastínicas. Calcificación en el lóbulo tiroideo derecho . Estructura ósea sin lesiones destructivas o infiltrativas. Cambios degenerativos de columna dorsal.

Impresión:
Examen sin evidencia de lesiones focales sospechosos. Resolución del nódulo pulmonar derecho descrito previamente. Cardiomegalia. Aumento de calibre de la arteria pulmonar. Aterosclerosis aórtica.